TC de tórax
Descripción de hallazgos: Árbol traqueo-bronquial principal permeable. Pulmones sin imágenes de condensación. Persisten sin variaciones las múltiples opacidades nodulares sólidas y subsólidas bilaterales. El de mayor tamaño en el segmento apical del LSD, mide 12 mm (imagen 34), sin cambios. No han aparecido nuevos nódulos. Superficies pleurales y pericardio sin alteraciones. Corazón de tamaño normal. Grandes vasos mediastínicos de calibre y trayecto conservado. Placas ateromatosas calcificadas aórticas y de vasos coronarios. No se observan linfonodos mediastínicos aumentados de tamaño. Esqueleto torácico sin evidencias de lesión ósea traumática ni destructiva. Pequeñas hernias diafragmáticas posteriores con contenido adiposo.
Impresión diagnóstica: Nódulos pulmonares bilaterales, sin cambios respecto a estudio previo. Ateromatosis aortocoronaria.